Tomografía computada de tórax

Hallazgos:
Banda parenquimatosas retráctil con algunas bronquiectasias por tracción en el LSD y LID. No se observa imágenes de condensación. Opacidades nodulares de bordes irregulares de hasta 10 mm en el LM y segmento apical del LID (imagen 81). Nódulo de 3 mm en el lóbulo inferior derecho (imagen 72). Superficies pleurales y pericardio sin alteraciones. No se aprecia derrame pleural. Crecimiento auricular izquierdo. Calcificaciones coronarias. Calcificacion leve del anillo mitral. Aorta y arteria pulmonar de calibre normal. Placas parietales parcialmente calcificadas en aorta y vasos supra-aorticos. No se evidencia adenopatías mediastínicas. Foco de enostosis en el pedículo derecho de T11. Fractura antigua del 9° arco costal derecho. Cambios postquirúrgicos en esófago distal.

Impresión:
Nódulos pulmonares, de naturaleza indeterminada. Se sugiere controlar. Banda parenquimatosas con leve retracción del parénquima y vía aerea adyacente en LSD y LID, de aspecto secuelar. Ateromatosis aorto-coronaria y de vasos supra-aorticos.